Hallazgos: Adquisición realizada en espiración. Nódulo de aspecto polipoideo en nacimiento de bronquio para lóbulo medio que mide 12 x 6 mm, con densidad en rango adiposo (-88UH) que determina atelectasia completa de éste. Grandes vasos mediastínicos de trayecto y calibre normal. Calcificaciones parietales aórticas supra e infradiafragmáticas y en arterias coronarias. Calcificaciones en la válvula aórtica. Engrosamiento del intersticio axial difuso y bilateral, de predominio basal y posterior. Derrame pleural bilateral y condensación en lóbulo inferiores asociado al derrame. No se observa linfonodos mediastínicos aumentados de tamaño. Corazón aumentado de tamaño.
Impresión: Atelectasia del lóbulo medio Nódulo endofítico de bronquio para lóbulo medio. Derrame pleural bilateral. Condensación en lobulos inferiores asociado al derrame. Ateromatosis aortica de arterias coronarias. Calcificaciones en la valvula aortica.